Informe de TC de tórax
Descripción de hallazgos: Arbol tráqueo bronquial principal permeable, de calibre conservado. Pulmones bien insuflados, sin imágenes de condensación. Pequeño nódulo de 3 mm. yuxta-cisural, en el segmento ápico posterior del lóbulo superior izquierdo. Fenómenos atelectásicos bibasales. No se observa derrame pleural. Corazón de tamaño conservado. No se observa derrame pericárdico. Grandes vasos mediastínicos de calibre y trayecto normales. No se identifican linfonodos mediastínicos aumentados de tamaño. Esqueleto óseo torácico sin lesiones destructivas.
Impresión: Sin evidencias de diseminación torácica. Pequeño nódulo pulmonar sugerente de un linfonodo.